Tomografía computada de tórax

Hallazgos:
Se obtuvo buena opacificación de territorio arterial pulmonar, la arteria pulmonar principal es de calibre normal, no se identifica defectos de llene hasta el nivel segmentario. La relación de diámetro entre ventrículo derecho y ventrículo izquierdo es menor a 1. En el parénquima pulmonar no observo foco de condensación, atelectasias lineales bibasales. Árbol tráqueo-bronquial principal permeable. Gran bocio difuso, con densidad heterogénea y adenopatías peritiroideas. Determina disminución leve del diámetro coronal de la traquea. No hay derrame pleural ni pericárdico. Aorta torácica de calibre normal, sin flap de disección ni hematoma.

Impresión diagnóstica:
Examen sin evidencias de tromboembolismo pulmonar ni síndrome aortico agudo. Gran bocio intratoracico, posiblemente secundario a tiroiditis.